Informe de TC de tórax
Descripción de hallazgos: Examen técnicamente regular, con opacificación de la arteria pulmonar y sus ramas en el límite inferior recomendado. No se observan defectos de llene en el árbol arterial pulmonar compatibles con trombos. Tronco de la arteria pulmonar de tamaño normal. Cámaras cardiacas de tamaño conservado, con relación VD/VI menor a 1. Grandes vasos mediastínicos sin alteraciones. No se observan linfonodos mediastínicos aumentados de tamaño. Superficies pleurales y pericardio sin alteraciones. No hay derrame pleural. Árbol traqueo-bronquial principal permeable. Mínima y aislada atelectasia lineal basal izquierda. Pulmones adecuadamente insuflados, sin imágenes de condensación ni nódulos sospechosos. Esqueleto torácico sin lesiones traumáticas ni infiltrativas evidentes.
Impresión diagnóstica: Examen sin evidencias de tromboembolismo pulmonar. Mínima y aislada atelectasia lineal basal izquierda.